TC de tórax
Descripción de hallazgos: Árbol troqueo-bronquial principal permeable. Nódulo de 6 mm. en examen anterior del lóbulo inferior derecho sin variación. Signos de linfagitis carcinomatosa caracterizado por aumento de la densidad del parénquima en vidrio esmerilado, septos engrosados y engrosamiento del intersticio peri-bronquial, que se distribuyen preferentemente en los lóbulos inferiores, lóbulo medio y língula, de similar cuantía que en estudio previo. No observo derrame pleural ni pericárdico. El tejido adiposo mediastínico se observa aumentado difusamente de densidad, sin observarse masas ni adenopatías. Aorta torácica tortuosa, con ateromatosis parietal. Arteria pulmonar permeable. Corazón de tamaño normal, con adelgazamiento antero-septo-apical compatible con secuela de infarto.
Impresión: Control de Ca de mama en tratamiento, persiste nódulo del lóbulo inferior derecho y signos de linfagitis carcinomatosa sin variaciones significativas. El aumento descrito en la densidad del tejido adiposo mediastínico puede corresponder a fenómeno de fibrosis.